Informe de TC de tórax

Descripción de hallazgos:
Se ha instalado un reservorio de quimioterapia en la región pectoral derecha, con extremo distal del catéter en la unión cavo atrial. Escasas burbujas en torno al reservorio subcutáneo. Se ha retirado el drenaje pleural izquierdo. Tráquea y bronquios derecho e izquierdo permeables. Los bronquios lobares izquierdos son de menor calibre y presentan engrosamiento de las paredes bronquiales, oclusión del bronquio del lóbulo superior izquierdo y la língula. El extenso derrame pleural izquierdo es de menor cuantía, sin embargo, presenta signos de loculación y contenido hidroaéreo hacia apical. Engrosamiento pleural difuso y homogéneo a izquierda, con material denso de pleurodesis. Persisten signos de fibrosis pulmonar, caracterizados por retículo periférico, vidrio esmerilado y engrosamiento septal, con escaso panal, sin cambios. Enfisema paraseptal sustancial y trazas de enfisema centrolobulillar. El campo pulmonar izquierdo se ha expandido parcialmente presenta engrosamiento septal y opacidad en vidrio esmerilado difusa. En el campo pulmonar derecho han aparecido múltiples focos parcheados de opacidad en vidrio esmerilado asociado retículo fino. Persisten las múltiples adenopatías mediastínicas, hiliares y de cadenas mamarias, con conglomerado adenopático subaórtico y paraaórtico de mayor tamaño, actualmente mide hasta 11 mm. Se extiende hacia el parénquima pulmonar izquierdo sin poder indentificar claramente un plano de clivaje en este estudio sin contraste. Persistencia de la calcificación de la pared anteroseptoapical del VI, compatible con secuela de infarto. Leve derrame pericárdico. Grandes vasos mediastínicos de calibre conservado. Algunas placas calcificadas parietales en aorta y en vasos coronarios. Esqueleto torácico sin lesiones de aspecto agresivo. Cambios degenerativos de columna vertebral. Nódulo hipodenso exofítico renal derecho de 33 mm, de aspecto quístico. Divertículos de colon no complicados.

Impresión:
Aparición de múltiples opacidades en vidrio esmerilado, especialmente en el pulmón derecho con respecto a estudio previo, plantean cuadro inflamatorio infeccioso ¿neumonía viral?. Hidroneumotórax izquierdo, pleurodesis, menor cuantía del derrame pleural. Aumento de tamaño del conglomerado adenopatico izquierdo y persistencia de las adenopatias mediastínicas bilaterales, hiliares y en cadena mamaria interna izquierda. Aumento del derrame pericárdico, actualmente leve. Disminución del calibre los bronquios lobares izquierdos.